TC de tórax

Descripción de hallazgos:
Árbol traqueo-bronquial principal permeable. No se identifica foco de condensación. Múltiples nódulos pulmonares bilaterales de distribución aleatoria, algunos de ellos de mayor tamaño que en examen previo. Por ejemplo, el de mayor tamaño mide 24 mm (imagen 163) peribroncovascular en el lóbulo inferior derecho (previamente de 20 mm) y otro también peribroncovascular en el lóbulo superior derecho aumentó de 14 a 21 mm. Algunos nódulos improntan estructuras bronquiales. Superficies pleurales sin alteraciones. No se observa derrame pleural Pericardio sin alteraciones. Corazón de tamaño normal Grandes vasos mediastínicos de trayecto y calibre conservados. No se observa linfonodos mediastínicos aumentados de tamaño. Cambios quirúrgicos y clips metálicos cervicales anteriores, sin alteraciones del tejido adyacente. Foco esclerótico en el cuerpo vertebral T4, sin cambios. No se observa lesiones traumáticas ni destructivas. Hernia de la línea alba, con contenido adiposo y leve líquido. Quistes hepáticos.

Impresión:
Múltiples nódulos pulmonares bilaterales, algunos de ellos han aumentado de tamaño con respecto a examen previo. Resto sin variaciones.